Hallazgos:
Árbol tráqueo bronquial principal permeable. Pulmones adecuadamente insuflados, sin imágenes de condensación. Nódulo sólido del segmento basal lateral del LII, mide 11 mm (antes 9 mm) (Imagen 129). Nódulo sólido en segmento medial del LM, mide 5 mm (antes 3 mm), (Imagen 92). Nódulo sólido de 6 mm en el segmento basal anterior en el LID, de leve mayor tamaño (antes 5 mm) (Imagen 97). En el lóbulo superior izquierdo ha aparecido un nódulo sólido de 5 mm , no presente en estudio previo (Imagen 64). En el pulmón derecho han aparecido al menos otros dos nódulos sólidos, el mayor de 5 mm en el segmento basal posterior (Imagen 118) y otro en el segmento anterior del LSD de 3 mm (Imagen 45). Resto de los nódulos cisurales izquierdos, sin cambios. Superficie pleural y pericárdica sin alteraciones. Grandes vasos mediastínicos y corazón de tamaño normal. Ya no se aprecian los defectos de llene endoluminal en el origen de las arterias para los segmentos basales del lóbulo inferior izquierdo, presentes en estudio previo. No se observan adenopatías mediastínicas. No se aprecian lesiones óseas destructivas. Reservorio de quimioterapia en región pectoral izquierda, con catéter venoso con extremo distal en vena cava superior. Nódulo tiroideo derecho de 4 mm.

Impresión diagnóstica:
Control de nódulos pulmonares sólidos, los cuales se observan de mayor tamaño respecto a estudio previo. Han aparecido al menos 3 nuevos nódulos pulmonares según lo descrito. Nódulo tiroideo derecho. Sin evidencias de tromboembolismo actual.